TOMOGRAFÍA COMPUTADA DE TÓRAX

HALLAZGOS:
Árbol traqueo-bronquial principal permeable. Engrosamiento parietal bronquial bilateral, siendo mayor en lóbulos inferiores, particularmente a izquierda donde además se aprecian fenómenos de impactación mucosa. Prácticamente se han resuelto los pequeños focos de relleno alveolar y en vidrio esmerilado más significativos, persistiendo algunas imágenes de relleno en el LII y un pequeño foco de condensación en el segmento posterior del LSD, el cual también se observa de menor tamaño. Han disminuido en número y extensión las múltiples opacidades nodulares centrolobulillares multifocales, con morfología tipo árbol en brote. Se han hecho evidentes algunas pequeñas imágenes quísticas y otras cavitadas de pared gruesa en lóbulos superiores e inferior izquierdo, las de mayor tamaño ya conocidas, en los segmentos posterior del LSD y superior del LII. No han aparecido nuevos focos de condensación. No se observa derrame pleural ni pericárdico. Corazón de tamaño normal. Grandes vasos mediastínicos de trayecto y calibre normales. Adenopatías mediastínicas de hasta 11 mm prevasculares. También se observan algunos linfonodos prominentes cervicales bajos y axilares bilaterales de 11mm. Esqueleto torácico sin lesiones traumáticas ni infiltrativas

IMPRESIÓN:
Signos de bronquiolitis infecciosa multifocal y un foco de condensación en lóbulo superior derecho, con menor compromiso pulmonar respecto a estudio previo. En este control se han hecho evidentes algunos quistes pulmonares y persistencia de pequeñas cavitaciones, como hallazgos compatibles con diagnóstico de referencia (neumocistis). No han aparecido nuevos focos de condensación. Adenopatías mediastínicas y axialres, posiblemente reactivas.